Tomografía computada de tórax
Hallazgos: Los pequeños nódulos pulmonares descritos previamente no presenta cambios. Ha aparecido una masa lobulada, de aspecto neoplásico en el LID adyacente a los bronquios del segmento basal posterior y lateral, de 3,3 x 2,8 cm en el eje axial, medido en ventana mediastínica. Leve enfisema pulmonar sin cambios. Superficies pleurales normales, sin derrame. Grandes vasos del mediastino y corazón sin cambios. No se observan linfonodos hiliares o mediastínicos aumentados de tamaño. Aterosclerosis aórtica. Anastomosis esófago entérica de aspecto tomográfico conservado. En la región cervical derecha se observa una masa de 3 cm de diámetro, de contorno parcialmente limitado, que rechaza la carótida y la vena yugular. No se observan lesiones óseas.
Impresión: Aparición de una masa en el LID de aspecto neoplásico, con mayor probabilidad un implante secundario. Masa cervical derecha que debe corresponder a una adenopatía. Resto del estudio sin variaciones.